TOMOGRAFÍA COMPUTADA DE TÓRAX
HALLAZGOS: Árbol tráqueo-bronquial principal permeable. Pulmones adecuadamente insuflados, sin imágenes de condensación. Persisten pequeños nódulos pulmonares vistos en exámenes previos sin cambios. Superficies pleurales y pericardio sin alteraciones. Corazón de tamaño normal. Grandes vasos mediastínicos de trayecto y calibre conservado. Catéter de reservorio en el tejido subcutáneo pectoral izquierdo con su extremo distal en aurícula derecha. No se observan linfonodos mediastínicos aumentados de tamaño. No se observan lesiones óseas traumáticas ni destructivas.
IMPRESIÓN DIAGNÓSTICA: Pequeños nódulos pulmonares estables.